Informe de TC de tórax

Hallazgos:
Vía aérea principal permeable. No se observan focos de condensación. Persiste opacidad nodular alargada en segmento lingular inferior, de 9 mm, sin variaciones significativas. Banda parenquimatosa densa, asociada a algunos fenómenos de retracción en parénquima adyacente en el segmento anterior del lóbulo superior derecho, sin cambios. Imagen quística de 8 mm en el lóbulo inferior derecho, también sin cambios. No se observa derrame pleural. Grandes vasos mediastínicos de calibre y trayecto conservados, con placas de ateroma calcificadas parietales aórticas y en troncos supraaórticos. Linfonodos mediastínicos de tamaño normal, varios de ellos calcificados. Corazón de tamaño normal. Gruesas calcificaciones en región mamaria derecha. Imágenes osteoblásticas en cuerpos vertebrales dorsales, sin cambios.

Impresión diagnóstica:
Opacidad nodular lingular de naturaleza indeterminada, sin cambios. Ateromatosis aórtica y de troncos supraaórticos.